TC de tórax
Hallazgos: Árbol traqueo-bronquial principal permeable. Atelectasia casi completa del lóbulo medio y subsegmentarias del lóbulo inferior derecho. No se observan nódulos. Leve derrame pleural derecho. Pericardio sin alteraciones. Corazón de tamaño normal. Grandes vasos mediastínicos de trayecto y calibre normales, con placas ateromatosas aórticas. Linfonodo paratraqueal inferior derecho aumentado de tamaño, de 9,5 cm de diámetro menor. Fracturas en los 5° y 7° arcos costales anteriores derechos y en 5° y 6° arcos costales anteriores izquierdos Se observa un hematoma en relación a las fracturas costales derechas asociado a un hamotorax loculado, con burbujas de gas en su interior y enfisema de partes blandas, que mide 14,7 x 7,4 x 8,2 cm en sus diámetros antero-posterior, transversal y céfalo-caudal respectivamente.
Impresión: Fracturas costales bilaterales asociadas a un hematoma y a hemo-hidrotorax loculado derecho. Leve derrame pleural derecho. Atelectasia casi completa del lóbulo medio y subsegmentarias del lóbulo inferior derecho.